Tomografía computada de tórax

Hallazgos:
Árbol traqueo-bronquial principal permeable. No se identifican imágenes de condensación. Nódulo de 5 mm de diámetro en el LII, sin cambios respecto a estudio previo (imagen 110). No se observan otros nódulos mayores de 4mm. Superficies pleurales y pericardio sin alteraciones. Corazón de tamaño normal. Grandes vasos mediastínicos de trayecto y calibre normales. No se observan linfonodos mediastínicos aumentados de tamaño. Esqueleto torácico sin lesiones traumáticas ni infiltrativas evidentes. Osificación del ligamento longitudinal anterior a nivel dorsal, hallazgos compatibles con hiperostosis esqueletica difusa idiopatica. Esteatosis hepática difusa. Pequeño nódulo adiposo suprarrenal izquierdo benigno.

Impresión:
Nódulo pulmonar izquierdo de naturaleza indeterminada, sin cambios.